TOMOGRAFÍA COMPUTADA DE TÓRAX

HALLAZGOS:
Vía aérea principal permeable. Han aparecido extensos focos de condensación que comprometen gran parte de los lóbulos superiores y regiones peribroncovasculares de lóbulo medio y lóbulo inferior izquierdo. Derrame pleural moderado bilateral mayor a derecha, significativamente mayor que en examen previo. Grandes vasos mediastínicos de calibre conservado. Calcificaciones parietales aórticas. Corazón de tamaño conservado. Calcificaciones en el anillo mitral y en el trayecto de las arterias coronarias. No se observa derrame pericárdico. Linfonodos mediastínicos no mayores de 10 mm. Catéter central yugular derecho con extremo distal en vena cava superior. Aumento de densidad del tejido adiposo subcutáneo de la pared toracoabdominal compatible con edema. Fractura por aplastamiento del cuerpo vertebral T12. Fracturas costales bilaterales. Tenues pequeñas imágenes escleróticas en el cuerpo del esternón, inespecíficas.

IMPRESIÓN DIAGNÓSTICA:
Extensa neumonía multifocal. Derrame pleural bilateral moderado, mayor que en examen previo. Ateromatosis aortocoronaria. Fractura de cuerpo vertebral T12.